DESCRIPCIÓN DE HALLAZGOS:
Artefacto de movimiento que limita parcialmente estudio. Opacificación suficiente de la arteria pulmonar sus ramas lobares y segmentarias. En éstas condiciones no se observan defectos de llenado en la circulación arterial pulmonar compatibles con trombos. Tronco de la arteria pulmonar de calibre normal, mide 27 mm. Reflujo del contraste a venas suprahepáticas. Aorta de calibre normal, con ateromatosis, también visible en los troncos arteriales supraaórticos. Corazón globalmente aumentado de tamaño, con relación VD/VI < 1. Ateromatosis coronaria. Calcificaciones en plano valvular aórtico. No se observa derrame pericárdico. Vía aérea central permeable. Escasas secreciones traqueales. Engrosamiento septal liso difuso bilateral, asociado a vidrio esmerilado difuso, de predominio central. Múltiples lesiones quísticas aéreas pulmonares de hasta 28 mm, presentes en todos los lóbulos, que predominan en las regiones medias. Derrame pleural bilateral de moderada cuantía, no loculado y con densidad líquida. Atelectasias parciales pasivas de ambos lóbulos inferiores. Adenopatías paratraqueales superiores e inferiores, prevasculares y cervicales bajas de hasta 13 mm. No se observan lesiones de aspecto agresivo en el esqueleto torácico. Algunos signos de daño hepático crónico. Edema perirrenal bilateral. Divertículos de colon no complicados en segmentos visibles del abdomen.

IMPRESIÓN DIAGNÓSTICA:
Sin evidencia de tromboembolismo pulmonar. Signos de edema pulmonar agudo asociados a moderado derrame pleural bilateral. Cardiomegalia global. Degeneración esclerótica valvular aórtica. Adenopatías cervicales bajas y mediastínicas, inespecíficas. Ateromatosis aortocoronaria y supraaórtica.